Informe de TC de tórax

Descripción de hallazgos:
Tráquea y vía aérea principal permeables. Pulmones bien insuflados, sin condensación ni nódulos. No se observa derrame pleural ni neumotórax. Grandes vasos medastínicos de calibre normal, sin alteraciones. No se observan adenopatías mediastínica aumentadas de tamaño. Corazón de tamaño normal. No se observa derrame pericárdico. Estudio con ventana ósea no demuestra lesiones óseas traumáticas.

Impresión:
Estudio sin hallazgos patológicos.